Informe de TC de tórax

Hallazgos:
Árbol tráqueo bronquial principal permeable, banda atelectásica subsegmentaria lingular. No se observan imágenes de condensación. Nódulo pulmonar en vidrio esmerilado en segmento posterior del lóbulo superior derecho, sin cambios de tamaño ni morfología respecto a examen previo ( imagen 75). Opacidad alargada paracisural en segmento superior del lóbulo inferior derecho, sin cambios respecto a estudio previo (imagen 91). No se observan otras imágenes nodulares. Superficies pleurales sin alteraciones. Corazón de tamaño normal. Pericardio sin alteraciones. Vasos mediastínicos de calibre y trayecto conservado. Reservorio de quimioterapia en pared torácica derecha, con extremo distal en vena cava superior. No se observa linfonodos mediastinicos aumentados de tamaño. Aumento de tamaño de la glándula tiroides, con imágenes nodulares en su interior, sin cambios respecto a estudio previo. Cambios degenerativos multisegmentarios en columna dorsal. No se observan lesiones destructivas en esqueleto óseo torácico.

Impresión diagnóstica:
Examen sin cambios significativos respecto a estudio previo.